TC DE TÓRAX

HALLAZGOS:
Árbol tráqueo-bronquial principal permeable. Engrosamiento difuso de las paredes bronquiales. Atelectasia del LSD asociada a opacidades retráctiles, parcialmente calcificadas y que miden 14 mm (imagen 41) y 15 mm (imagen 42) respectivamente, ésta última es de aspecto pseudonodular. Nódulo sólido no calcificado, espiculado y que mide 7 mm en el segmento ápico posterior del LSI (Imagen 70). Opacidad en banda de aspecto atelectásico en el LII. Extenso enfisema centrolobulillar y paraseptal bilateral y de predominio en LS, con bulas apicales derechas. No se observa derrame pleural. Linfonodos mediastínicos e hiliares calcificados, todos ellos menores a 10 mm. Corazón de tamaño normal. Grandes vasos mediastínicos de trayecto y calibre normal. Placas de ateroma calcificadas en las arterias coronarias y en la aorta. Hernia diafragmática postero lateral izquierda.

IMPRESIÓN:
Nódulo sólido de aspecto sospechoso en el LSI. Atelectasia del LSD y opacidades pseudonodulares, posiblemente de origen residual. Extenso enfisema centrolobulillar y paraseptal. Ateromatosis coronaria y aórtica.